HALLAZGOS: Arteria pulmonar de calibre normal con adecuada permeabilidad de sus ramas principales y segmentarias sin defectos endoluminales sugerentes de trombosis. Aorta permeables y de calibre normal. Corazón de tamaño conservado sin derrame pericardico Traquea y bronquios principales permeables y de calibre normal No haya denopatias mediastínicas Campos de transparencia conservada sin imágenes de condensación ni nodulos.